Informe de TC de tórax
Antecedentes: Lesión en vidrio esmerilado del lóbulo inferior izquierdo. Se compara con examen de agosto de 2018.
Descripción de hallazgos: Vía aérea principal permeable. No se observa focos de condensación ni nódulos pulmonares sospechosos. En particular, se han resuelto las opacidades en vidrio esmerilado del lóbulo inferior izquierdo. Superficie pleural lisa, sin derrame. Grandes vasos mediastínicos permeables y de calibre normal. Corazón de tamaño normal, no se observa derrame pericárdico. Linfonodos mediastínicos e hiliares normales. Esqueleto torácico sin lesiones de aspecto agresivo. Nódulo exofítico renal izquierdo hipodenso, posiblemente quiste.
Impresión: Sin hallazgos patológicos.